Tomografía computada de tórax
Descripción de hallazgos: Tráquea y bronquios principales permeables. Vasos mediastínicos de trayecto y calibre normales. Tronco de arteria pulmonar mide 20 mm. No se observa focos de condensación. Persisten pequeños nódulos sólidos en segmento basal lateral del lóbulo inferior izquierdo de 3 y 4 mm (Imágenes 211, 234 y 237), sin cambios. No se observa aparición de nuevos nódulos. Corazón de tamaño normal. No se observa derrame pericárdico. No se observa linfonodos mediastínicos aumentados de tamaño. Esqueleto torácico sin lesiones traumáticas ni destructivas. Reservorio de quimioterapia en región pectoral izquierda, con extremo distal en vena cava superior, sin cambios.
Impresión: Pequeños nódulos pulmonares del lóbulo inferior izquierdo, estables.